INFORME DE TC DE TÓRAX

HALLAZGOS:
Árbol traqueo bronquial principal permeable. Pulmones sin imágenes de condensación. No se observa nódulos pulmonares de aspecto sospechoso. Leve enfisema paraseptal. No se observa derrame pleural. Superficies pleurales y pericardio sin alteraciones. Corazón de tamaño normal. Calcificaciones en arterias coronarias y raíz aórtica. Grandes vasos mediastínicos son trayecto habitual. El tronco de la arteria pulmonar mide 27 mm. Linfonodos mediastínicos de tamaño normal, algunos con pequeñas calcificaciones. No se observa lesiones óseas infiltrativas en el esqueleto torácico.

IMPRESIÓN:
Leve enfisema pulmonar. Ateromatosis aortocoronaria.